TC DE TÓRAX
HALLAZGOS: Árbol traqueo-bronquial principal permeable. Artefactos por movimiento respiratorio hacia los lóbulos inferiores. Pulmones sin imágenes de condensación ni nódulos sospechosos. Se observa una hernia diafragmática paracardíaca anterior derecha, de contenido adiposo, que mide aproximadamente 40 x 38 x 47mm en eje axial, anteroposterior y cefalocaudal respectivamente. Dicha hernia condiciona atelectasias subsegmentarias del segmento medial del lóbulo medio. Atelectasia subsegmentaria del segmento posterior del lóbulo inferior izquierdo. No se observa derrame pleural. Corazón de tamaño normal. No se observa derrame pericárdico. Grandes vasos mediastínicos de trayecto y calibre normales. No se observan linfonodos mediastínicos aumentados de tamaño. Esqueleto torácico sin lesiones infiltrativas.
IMPRESIÓN: Hernia de Morgagni derecha, no complicada.